Hallazgos:
La masa ubicada en mediastino anterior ha disminuido de tamaño, actualmente mide 9,5 x 9,7 x 11 cm, de realce homogéneo. Engloba el tronco de la arteria pulmonar, la aorta ascendente, arco aórtico y el origen de los vasos supraaórticos, así como también la vena innominada y vena cava superior. Las adenopatías subcarinales e hiliares bilaterales se han resuelto. El conglomerado de adenopatías paracardíacas también ha disminuido significativamente de tamaño, actualmente mide 20 mm. Ha aumento el derrame pleural derecho, actualmente moderado, de densidad líquida, sin tabiques. Se asocia a leve engrosamiento pleural, de menor grosor que en examen previo, sin realce de ésta. Derrame pleural izquierdo de leve cuantía, sin cambios. Leve derrame pericárdico, sin cambios. Mínimo neumotórax loculado basal anterior y cisural derecho. Se ha retirado el tubo de drenaje pleural. Corazón de tamaño normal. Tráquea y bronquios principales permeables. No se identifica imágenes de condensación. Atelectasia del lóbulo inferior derecho y lineales en el lóbulo medio y lóbulo inferior izquierdo, sin cambios. No se observa nódulos pulmonares sospechosos. Catéter yugular derecho, con extremo en vena cava superior. Menor calibre de la vena yugular interna izquierda, se encuentra permeable. Esqueleto torácico sin lesiones de aspecto infiltrativo.

Impresión:
Masa mediastínica anterior y adenopatías mediastínicas e hiliares, concordantes con antecedente clínico, de significativo menor tamaño. Derrame pleural derecho moderado e izquierdo leve. Leve neumotórax loculado derecho. Resto sin cambios significativos.